Descripción de hallazgos: Examen técnicamente adecuado, con buena opacificación de la arteria pulmonar y ramas principales. No se identifican defectos de llene endoluminales sugerentes de trombos en el árbol arterial pulmonar. Leve aumento de tamaño del VI. Relación VD /VI menor de 1. Tronco de la arteria pulmonar de calibre normal, mide 26 mm. Tráquea y bronquios principales permeables. No se identifican focos condensación ni nódulos pulmonares sospechosos. Bandas atelectásicas subsegmentarias basales izquierdas. No se observa derrame pleural ni pericárdico. Calcificación aislada en raíz aórtica. Aorta tubular ascendente distal de hasta 4,2 cm. Restantes segmentos de aorta torácica de calibre normal. Leve ateromatosis cálcica en cayado aórtico. Esqueleto torácico sin lesiones agresivas evidentes. Cambios degenerativos en columna vertebral. No se identifican adenopatías en mediastino. No se observa aumento de volumen de la glándula tiroides. Como hallazgo incidental en abdomen se aprecia un aneurisma calcificado de una arteria segmentaria renal derecha de 10 mm y un pequeño cálculo de 4 mm renal derecho
Impresión: Examen sin evidencias de tromboembolismo pulmonar. Leve dilatación ventricular izquierda. Ateromatosis aórtica, con leve dilatación de la aorta ascendente. Nefrolitiasis derecha.